Hallazgos:
Árbol tráqueo-bronquial principal permeable. Bronquectasias cilíndricas y varicosas en lóbulos superior derecho, língula y segmento superior del lóbulo inferior derecho. Pulmones hipoinsuflados, no se observan imágenes de condensación. Nódulos en segmentos anterior del lóbulo superior derecho, lateral del lóbulo medio, basal posterior del lóbulo inferior izquierdo y el mayor de 6.5mm en el segmento posterior del lóbulo superior izquierdo en situación subpleural. En ambos lóbulos inferiores se observan densidades lineales curvilineas subpleurales con estructuras bronquiales dilatadas en su espesor de aspecto atelectasico. Se observan imágenes similares en lóbulo medio. Discretas zonas de enfisema centrolobulillar en lóbulos superiores. No se observa derrame pleural. Grandes vasos mediastínicos de trayecto normal. Dilatación del tronco de arteria pulmonar. Placas de ateroma calcificadas en aorta torácica. Linfonodos prevasculares y en ventana aorto pulmonar de hasta 10mm. Corazón de tamaño normal. Aumento de tamaño del lóbulo tiroideo izquierdo, con nódulo hipodenso de 10mm.

Impresión:
Enfermedad de vía aérea caracterizada por bronqiuectasias en los segmentos mencionados. Densidades lineales parenquimatosas subpleurales que pueden corresponder a fenómenos atelectásicos como manifestación incipiente de fibrosis. Leve enfisema pulmonar. Dilatación de arteria pulmonar. Ateromatosis cálcica de aorta torácica. Bocio nodular izquierdo.